TC de tórax
Hallazgos: Vía aérea principal permeable, con algunas secreciones traqueales. Trazas de enfisema centroacinar. Focos de vidrio esmerilado en todos los lóbulos, con discreto predominio en los inferiores, de distribución periférica y peribroncovascular. Atelectasias en ambos campos pulmonares, de aspecto hipoventilatorio. No se identifican nódulos sospechosos. Nódulo intracisural derecho de 7 mm (imagen 200), de forma poligonal, compatible con linfonodo. No se observa derrame pleural ni pericárdico. Corazón tamaño normal. Ateromatosis coronaria. Grandes vasos mediastínicos de calibre normal. Ateromatosis aórtica y de vasos supraaórticos. No se observan linfonodos mediastínicos aumentados de tamaño. Esqueleto torácico sin lesiones traumáticas ni destructivas. Clips quirúrgicos en el lecho vesicular.
Impresión diagnóstica: Neumonía multifocal, con parón sugerente de COVID-19. Mínimo enfisema pulmonar. Ateromatosis aortocoronaria y de vasos supraaórticos.